Tomografía computada de tórax

Hallazgos:
Traquea y bronquios principales permeables. Persisten opacidades reticulares asociadas a bronquiectasias por tracción de distribución periférica y basal, sin variación respecto al examen previo. No observo imagen de condensación ni derrame pleural. Grandes vasos mediastínicos de calibre y trayecto conservado Placas de ateroma calcificadas en aorta torácica, ramas supraaorticas y válvulas mitral y anillo valvular aortica.. No observo linfonodos mediastinicos ni hiliares mayores a 10mm. Dilatación de la vía biliar extrahepatica, a nivel del hepatocoledoco mide 8 mm, no observando un factor obstructivo eviente.

Impresión diagnóstica:
Enfermedad pulmonar difusa fibrosa asociada a colagenopatía, sin cambios con respecto a examen del 2012. Ateroesclerosis de aorta y ramas supraaorticas. Dilatación de la via viliar extrahepatica, sin factor obstructivo evidente.